Tomografía computada de tórax
Hallazgos: Árbol traqueo-bronquial principal permeable. El examen en ventana pulmonar presenta artefactos por movimiento, lo que disminuye la calidad del examen. En estas condiciones se aprecian condensaciones pulmonares bibasales, con respeto parcial de los segmentos superiores de ambos lóbulos inferiores y asociado a derrame laminar a derecha. Se observa otro pequeño foco de condensación en el lóbulo medio. Atelectasias subsegmentarias en el lóbulo medio y en la lingula. Discretas zonas de enfisema centrolobulillar y paraseptal bilateral. Corazón de tamaño normal. Pericardio sin alteraciones. Grandes vasos mediastinicos de calibre y trayecto conservados. Como variante anatomica se aprecia origen en el arco aortico de la arteria vertebral izquierda. Ateromatosis calcica de la aorta, origen grandes vasos aorticos, tronco braquiocefalico derecho y de las arterias coronarias. Se aprecia aumento del número y de tamaño de los linfonodos paratraqueales, subaorticos y subcarinales, llegando a medir estos ultimos hasta 12 mm en su eje menor. Esqueleto torácico sin lesiones de aspecto destructivo. Cambios degenerativos de la columna dorsal. Nódulo subcutáneo a nivel dorsal alto derecho, de baja densidad, que mide 30 mm de diámetro mayor y que impresiona improntar los músculos subyacentes sin invadirlos. Incidentalmente se aprecia lesión focal hipodensa en el lóbulo hepatico izquierdo, que mide 25 mm de diámetro mayor y otra lesión redondeada exofitica en el riñón derecho, hipodensa y que mide 28 mm de diámetro mayor.
Impresión: Focos de condensación bibasales y otro pequeño foco en el lóbulo medio, compatibles con neumonía multifocal. Derrame pleural derecho laminar. Enfisema pulmonar leve. Ateromatosis calcica aortica, de grandes vasos supra-aorticos y de arterias coronarias. Nódulo de aspecto quístico subcutáneo dorsal derecho.